Tomografía computada de tórax

Antecedentes clínicos:
Apnea. Limitación crónica al flujo aéreo. Tabaquismo.

Descripción de hallazgos:
Tráquea y bronquios permeables. Engrosamiento bronquial bilateral. No se observan focos de condensación ni nódulos mayores de 3 mm. Superficies pleurales sin engrosamientos o derrame. Aorta torácica y arteria pulmonar de calibre conservado. Placas de ateroma en la pared aórtica y arterias coronarias. Corazón de tamaño normal. No se observan adenopatías hiliares o mediastínicas. Linfonodos cervicales inferiores y axilares normales. Estructura ósea sin lesiones destructivas o infiltrativas. Colelitiasis como hallazgo incidental.

Impresión diagnóstica:
Signos inflamatorios bronquiales. Aterosclerosis aórtica y coronaria.